INFORME DE TC DE TÓRAX
HALLAZGOS: Vía aérea permeable. Pulmones adecuadamente insuflados, tenues opacidades bibasales subpleurales, que se revierte al adquirir en prono, de carácter hipo ventilatoria. No se observan condensaciones, nódulos ni cavitaciones en el parénquima pulmonar. Corazón de tamaño normal. Grandes vasos mediastínicos de calibre normal. No se observan linfonodos mediastínicos aumentados de tamaño. Glándula tiroides difusamente aumentada de tamaño, adenopatías infra tiroideas, Nódulo tiroideo izquierdo hipodenso de 14 mm, concordantes con antecedente de tiroiditis y quiste en estudios previos (ecografía de año 2010). Espondilosis y discopatía degenerativa torácica multisegmentarias.
IMPRESIÓN: Sin hallazgos patológicos a nivel pulmonar. Bocio, nódulo tiroideo izquierdo.